TC de tórax

Descripción de hallazgos:
Tráquea y bronquios principales permeables. Bronquiectasias bilaterales cilíndricas y quísticas sin cambios. Se han resuelto significativamente los focos de relleno alveolar y opacidad de esmerilado de la língula, del segmento posterior del lóbulo superior derecho y apicoposterior del lóbulo superior izquierdo, persistiendo algunas opacidad nodulares y las bandas pleuroparenquimatosa adyacentes, de aspecto residual. Los otros focos de relleno alveolar más pequeños periféricos en el segmento basal lateral del lóbulo inferior derecho, permanecen sin cambios. Nódulo pulmonar sólido subpleural de 6 mm en el segmento anterior del lóbulo superior derecho (imagen 132) de menor tamaño, otro de 6 mm en el segmento apicoposterior de lóbulo superior izquierdo (imagen 89), sin cambios. Ha aparecido una pequeña opacidad nodular de 7 mm en el lóbulo superior izquierdo (imagen 167), que en control anterior se apreciaba como una tenue área de opacidad en vidrio esmerilado. Opacidades parenquimatosas retractiles en el segmento apicoposterior del lóbulo superior izquierdo y basal posterior derecho, sin cambios respecto estudios del 2016. Cisura accesoria del lóbulo inferior derecho, como variante anatómica. Leve enfisema pulmonar paraseptal. Quiste pulmonar adyacente a la cisura menor de 20 mm en el lóbulo inferior derecho, sin variación. Bandas atelectásicas subsegmentaria en lóbulos inferiores y lóbulo medio, sin variación. No se observa derrame pleural ni pericárdico Corazón de tamaño normal. Calcificaciones coronarias. Arteria pulmonar de calibre conservado. Aorta con leve ateromatosis. Tronco vasculares supraaórticos de calibre normales. No se identifican adenopatías mediastínicas ni hiliares. Esqueleto torácico sin lesiones de aspecto destructivo ni infiltrativo evidentes.

Impresión:
Resolución significativa de los focos de relleno alveolar y opacidades en vidrio esmerilado que comprometían ambos lóbulos superiores y la língula, persistendo algunos pequeños focos nodulares subpleurales. También ha aparecido una pequeña opacidad nodular en lóbulo superior izquierdo La evolución descrita sugiere considerar el diagnóstico de neumonía organizada. Leve enfisema pulmonar. Bronquiolectasias bilaterales. Ateromatosis aórtica y de vasos coronarios.